INFORME DE TC DE TÓRAX
DESCRIPCIÓN DE HALLAZGOS: Tubo endotraqueal con extremo distal a 4 cms de la carina. Árbol traqueobronquial permeable. Contenido hipodenso en bronquio derecho que puede corresponder a secreciones, se sugiere controlar. Vía venosa central subclavia derecha con extremo distal en vena cava superior. Grandes vasos mediastínicos de trayecto normal. Derrame pleural derecho de gran cuantía y leve a izquierda. Compromiso pulmonar difuso caracterizado por áreas de atenuación en vidrio esmerilado y focos de condensación. Solo se observa respeto parcial del lóbulo medio. En el pulmon derecho se observa condensación prácticamente global del lóbulo inferior derecho posiblemente por atelectasia pasiva secundaria al derrame. Numerosos linfonodos mediastínicos y cervicales bajos aumentados de tamaño. Corazón de tamaño normal. No se observa derrame pericárdico. No se observa neumotórax.
IMPRESIÓN: Enfermedad pulmonar difusa, posiblemente por SDRA.l Derrame pleural derecho severo y leve a izquierda.